TC de tórax

Descripción de hallazgos:
Vía aérea principal permeable. No se observa imágenes de condensación. Pequeño nódulo calcificado paracisural derecho, benigno. No se observa derrame pleural ni neumotórax. Vasos mediastínicos de trayecto y calibre normales. Corazón de tamaño normal. No se observa linfonodos mediastínicos ni hiliares mayores de 10 mm.

Impresión diagnóstica:
Examen sin evidencias de compromiso secundario macroscópico intratorácico.